Tomografía computada de tórax
Hallazgos: Los defectos de llene en ramas de la arteria pulmonar derecha ya no son visibles, y estas tienen calibre normal. Árbol tráqueo-bronquial principal permeable. Atelectasia subsegmentaria en lóbulo medio y basal izquierda. Grandes vasos mediastínicos de trayecto y calibre normal. Catéter de quimioterapia en hemitórax izquierdo, cuyo extremo se ubica en vena cava superior. Pulmones bien insuflados, sin imágenes de condensación ni nódulos. Aumento de atenuación en vidrio esmerilado en segmento basal posterior izquierdo, posiblemente por fenómenos de aspiración. Bronquiectasias cilíndricas en ambos segmentos posteriores de lóbulo inferiores. Escaso enfisema paraseptal. No se observa derrame pleural. No se observa linfonodos mediastínicos aumentados de tamaño. Corazón de tamaño normal. Dilatación esofágica de contenido líquido. Esqueleto torácico sin alteraciones.
Impresión: Resolución de tromboembolismo pulmonar. No hay evidencia de diseminación torácica de neoplasia de base. Dilatación esofágica. Bronquiectasias cilíndricas en ambos segmentos posteriores de lóbulo inferiores. Atelectasias subsegmentarias de lóbulo medio y basal izquierda. Escaso enfisema pulmonar.